Hallazgos:
Vía aérea principal permeable. Pequeño traqueocele posterolateral derecho. No se observa imágenes de condensación. Bandas parenquimatosas densas y opacidades en vidrio esmerilado en los lóbulos inferiores, de aspecto residual. Nódulo pulmonar sólido de 13 mm en el segmento basal lateral del lóbulo inferior izquierdo, sin variaciones significativos de tamaño. Nódulos sólidos diafragmáticos posteriores izquierdos, el mayor de 39 mm, estables en tamaño. No se observa derrame pleural. Grandes vasos mediastínicos de calibre conservado, con placas de ateroma parietales parcialmente calcificadas aórticas y en troncos supraaórticos. Aumento de tamaño de la aurícula izquierda. Linfonodos mediastínicos de tamaño normal. Dispositivo marcapaso en pared torácica anterior izquierda con electrodo con extremo en ventrículo derecho.

Impresión:
Nódulo pulmonar izquierdo de naturaleza indeterminada, sin cambios. Nódulos sólidos diafragmáticos izquierdos, pudieran correspondera a implantes secundarios. Ateromatosis cálcica aórtica y de troncos supraaórticos. Dilatación de aurícula izquierda.